Hallazgos:
Árbol traqueo-bronquial principal permeable. No se observan imágenes de condensación ni nódulos sospechosos Persiste retículo subpleural en el segmento lateral del lóbulo medio asociado a alguna bronquiectasias por tracción, sin cambio respecto estudio previo. Presenta fino retículo subpleural en el aspecto posterior de la base derecha, similar estudio previo. Superficies pleurales y pericardio sin alteraciones. Corazón de tamaño normal. Grandes vasos mediastínicos de calibre y trayecto normales. El tronco de la arteria pulmonar mide 20 mm. Algunas placas ateromatosas calcificadas en arco aórtico y aorta descendente. No se observan linfonodos mediastínicos ni hiliares aumentadas tamaño. No se observan lesiones óseas traumáticas ni destructivas. Espondilosis dorsal.

Impresión:
Examen sin evidencia diseminación. Signos de enferme intersticial incipiente, sin cambios respecto a estudio previo. Ateromatosis cálcica aórtica.